Tomografía computada de tórax

Hallazgos:
Vía aérea principal permeable. Pequeñas áreas de vidrio esmerilado en los segmentos basales posteriores de ambos lóbulos inferiores, sugerentes de fenómenos hipoventilatorios. Pequeño nódulo calcificado basal posterior izquierdo. Imagen quística de 16 mm enfisematosa en el segmento anterior del lóbulo superior izquierdo. Pericardio y superficies pleurales sin alteraciones. Corazón de tamaño normal. Grandes vasos mediastínicos de calibre y trayecto normales. La aorta ascendente mide 33 mm y la descendente mide 27 mm. El tronco de la arteria pulmonar mide 29 mm. Placas ateromatosas calcificadas aórticas aisladas. Adenopatías paratraqueales superiores e inferiores, prevasculares y supraclaviculares bilaterales, homogéneas, que tiende a formar un conglomerado en la región cervical inferior derecha. Adnopatía retrocrural de 12 mm de diámetro menor. Esófago dilatado y con contenido en toda su extensión intratorácica. Esqueleto torácico sin alteraciones.

Impresión:
Adenopatías mediastínicas y supraclaviculares izquierdas sospechosas de diseminacion neoplasica. Ateromatosis aórtica